DESCRIPCIÓN DE HALLAZGOS:
Tronco de la arteria pulmonar de calibre normal. No se identifica defectos de llene sugerentes de trombo. Corazón de tamaño normal. Relación VD/VI menor a 1. Pericardio fino. Escasas densidades reticulares periféricas de aspecto intersticial en ambos pulmones , con escasos elementos de fibrosis (bronquiolectasias por tracción). No se observa panal. Nódulo sólido 6 mm de diámetro en el segmento apicoposterior de lóbulo superior izquierdo. Tráquea y bronquios principales permeables. Ateromatosis aórtica y coronaria. Pequeña hernia hiatal. No se observa linfonodos mediastínicos aumentados de tamaño. Filtro de vena cava inferior.

IMPRESIÓN:
Sin evidencia de tromboemblía pulmonar. Enfermedad intersticial con escasos elementos de fibrosis, con patrón posible VD. Pequeño nódulo pulmonar de naturaleza indeterminada en el lóbulo superior izquierdo. Ateromatosis aórtica y coronaria.